TC DE TÓRAX
DESCRIPCIÓN DE HALLAZGOS: Tráquea y bronquios principales permeables. El extremo distal del tubo endotraqueal se ubica a la altura de las clavículas. Línea venosa yugular derecha con extremo en vena cava superior. Sonda enteral en esófago con extremo distal en estómago. Aorta y arteria pulmonar permeables de calibre conservado. No se observan defectos de llene sugerentes de tromboembolismo pulmonar. Corazón de tamaño normal, derrame pericardico laminar. No se observan adenopatías mediastínicas. Persisten imágenes en vidrio esmerilado en ambos campos pulmonares que impresionan haber aumentado respecto a examen previo, asociado a aparición de imágenes quísticas en el lóbulo medio, la mayor de ellas de 7 mm. Las condensaciones en las bases pulmonares han disminuido, lo que puede estar determinado por el mayor grado de insuflación pulmonar. Nódulo lingular de naturaleza indeterminada sin cambios. Leve derrame pleural derecho.
IMPRESIÓN: Examen negativo para tromboembolismo pulmonar. Aumento de la extensión de las opacidades en vidrio esmerilado que comprometen ambos campos pulmonares asociado a aparición de pequeños quistes.